Descripción de hallazgos:
Tráquea y bronquios principales permeables. Bronquiectasias cilíndricas y varicosas bilaterales, mayores en el lóbulo medio y língula, algunas se asocian a tapones mucosos endoluminales. Múltiples pequeños focos de condensación periféricos, la mayoría nodulares, con halo en vidrio esmerilado, distribuidos en todos los lóbulos pulmonares. Otros focos nodulares de vidrio esmerilado puro en lóbulos superiores. Atelectasia - condensación hiperdensa (97 UH) de los segmentos medial del lóbulo medio, basal medial del lóbulo inferior derecho y lingular inferior, asociadas a bronquiectasias por tracción. Engrosamiento septal liso pulmonar bilateral. No se identifica derrame pleural. Pericardio sin alteraciones. Corazón aumentado de tamaño. Calcificaciones coronarias. Grandes vasos mediastínicos de calibre conservado. Ateromatosis parcialmente calcificada aórtica. Válvula aórtica con algunas calcificaciones. Adenopatía prevascular derecha de 10 mm. Marcapasos subcutáneo torácico anterior izquierdo, con extremo de electrodo en pared lateral del VD. Foco de enostosis en el cuerpo vertebral D5. No se observa lesiones óseas traumáticas ni destructivas. Nódulo calcificado de 10 mm en mama derecha. Aumento de densidad hepática en forma difusa (100 UH). Nódulos hipodensos de aspecto quístico renales izquierdos. Hernias diafragmáticas posteriores bilaterales con contenido adiposo.

Impresión diagnóstica:
Bronquiectasias bilaterales. Focos de vidrio esmerilado y nódulos pulmonares bilaterales, de naturaleza indeterminada, pudieran ser de origen inflamatorio. Se sugiere controlar en 6-8 semanas. Focos de condensación- atelectasia bilaterales hiperdensos, asociados a aumento difuso de la densidad hepática, que son sugerentes de depósito de amiodarona. Algunos signos de edema pulmonar. Cardiomegalia. Ateromatosis aortocoronaria. Adenopatía prevascular derecha.